TC de tórax

Descripción de hallazgos:
Aorta ascendente, arco aórtico y aorta descendente torácica son de calibre normal, sin imágenes sugerentes de disección, ni formaciones aneurismáticas. Vasos supraaórticos sin alteraciones. Tronco de la arteria pulmonar de 20 mm de diámetro. Cámaras cardiacas de tamaño conservado, con relación VD/VI < 1. Linfonodos mediastínicos e hiliares de tamaño normal. Algunos nódulos calcificados hiliares izquierdos. Superficies pleurales y pericardio sin alteraciones. Árbol traqueo-bronquial principal permeable. Pulmones adecuadamente insuflados, sin imágenes de condensación ni nódulos. Mínimas bandas lineales de aspecto atelectásico subsegmentario bibasales. Esqueleto torácico sin lesiones.

Impresión diagnóstica:
Examen sin evidencias síndrome aórtico agudo.